Descripción de hallazgos: Cambios postquirúrgicos de reparación CIA del tipo seno venoso superior, caracterizados por aumento de atenuación de los tejidos blandos y pequeña cantidad de líquido en mediastino anterior de 30 x 15 mm. No se aprecian colecciones en relación a la esternotomía ni signos de neumomediastino. Mínimo enfisema de las partes blandas de la pared torácica anterior. Tampoco se aprecia filtración del medio de contraste adyacente a los sitios de anastomosis. Segmentos evaluables de la arteria pulmonar y ramas principales sin defectos de llene que sugieran trombos. Se ha agregado leve derrame pleural a izquierda y laminar a derecha, así como moderado derrame pericárdico, más hacia el aspecto posterior donde mide hasta 19 mm de espesor. Árbol traqueobronquial principal permeable, con algunas secreciones traqueales. Se han hecho evidentes algunos focos de opacidad en vidrio esmerilado y condensación en la periferia del segmento anterior del lóbulo superior izquierdo. Atelectasias parciales de los segmentos posteriores de lóbulos superiores y del aspecto posterior de ambos lóbulos inferiores, mayores a izquierda. En particular en el segmento basal posterior de lóbulo inferior izquierdo se identifica un área del parénquima pulmonar atelectasiado con realce levemente irregular y que también puede corresponder a un foco de condensación. Dilatación de cámaras cardíacas derechas y del tronco de la arteria pulmonar, que mide 40 mm y no han variado significativamente. Aorta torácica de trayecto y calibre normales. No se observan linfonodos mediastínicos aumentados de tamaño. Resto del estudio sin nuevos hallazgos.
Impresión: Pequeño foco de condensación en lóbulo superior izquierdo de aspecto inflamatorio-infeccioso. Atelectasia parcial de ambos lóbulos inferiores, con posible foco de condensación a izquierda. Derrame pleural bilateral leve. Derrame pericárdico al menos moderado. Dilatación de cavidades cardiacas derecha y signos de hipertensión pulmonar, sin cambios. Cambios postquirúrgicos de reparación de CIA, con pequeña colección líquida en mediastino anterior, esperable en contexto post quirúrgico reciente.